INFORME DE TC DE TÓRAX

DESCRIPCIÓN DE HALLAZGOS:
Secuela de traqueostomía. La pared traqueal superior levemente engrosada e irregular, con una deformidad sacular de 10 mm de profundidad posterolateral derecha superior, sin signos de rotura. Secreciones traqueales, persiste contenido endoluminal hipodenso en el bronquio para el lóbulo inferior izquierdo, con extensión a bronquios segmentarios, que determina atelectasia completa de aquel lóbulo. Regresión completa de la opacidad en vidrio esmerilado con engrosamiento septal del segmento posterior del lóbulo superior derecho, previamente descrita. No se han agregado focos de condensación ni nódulos pulmonares. Derrame pleural izquierdo de leve cuantía, con engrosamiento y realce de las hojas pleurales y un pequeño lóculo de 7 mm de espesor en el lóbulo superior. Derrame pleural laminar derecho; ambos sin variaciones. No se observa neumotórax ni neumomediastino, tampoco colecciones líquidas en el mediastino. Linfonodos supraclaviculares y paracardíacos izquierdo de hasta 9 mm. En los planos adiposo subcutáneo profundo y muscular intercostal de la pared toracoabdominal lateral izquierda se observan colecciones líquidas de hasta 10 mm de espesor, con escasas burbujas de gas, realce de la pared y aumento de atenuación del tejido adiposo circundante. Resto del examen sin nuevos hallazgos que consignar.

IMPRESIÓN DIAGNÓSTICA:
Resolución de la opacidad en vidrio esmerilado del lóbulo superior derecho, previamente descrita. Cambios inflamatorios de la pared torácica toracoabdominal izquierda.